Tomografía computada de tórax
Hallazgos: Vía aérea principal permeable. No se observa focos de condensación ni nódulos sospechosos. Atelectasias subsegmentarias basales izquierdas. Leve derrame pleural izquierdo. Grandes vasos mediastínicos permeables y de calibre conservado. Catéter central derecho con extremo distal en vena cava superior. Corazón de tamaño normal. No se observa derrame pericárdico ni adenopatías mediastínicas. Algunos linfonodos axilares bilaterales levemente aumentados de tamaño. No se observa lesiones óseas destructivas.
Impresión: Leve derrame pleural izquierdo.